Tomografía computada de tórax

Hallazgos:
Artefacto por movimiento respiratorio. Vía aérea principal permeable, con abundantes secreciones en la tráquea proximal y bronquios segmentarios de língula y lóbulo inferior izquierdo. Intubación monobronquial derecha. Atelectasia de lóbulo medio y lóbulo inferior izquierdo. Atelectasia parcial del lóbulo inferior derecho. No se observa derrame pleural ni neumotórax. El tronco de la arteria pulmonar mide 33 mm. Calcificaciones parietales aórticas. Corazón aumentado de tamaño a expensas de las aurículas. Prótesis valvular mitral. Calcificaciones coronarias. No se observa derrame pericárdico. Linfonodos mediastínicos de tamaño normal. Tiroides heterogénea. Líquido peritoneal perihepático. Catéter central derecho con extremo distal en vena cava superior. Alambres de esternotomía continuos.

Impresión:
Intubación monobronquial derecha. Atelectasias bilaterales, con signos de obstrucción bronquial por secreciones en lóbulo inferior izquierdo y língula. Cardiomegalia. Dilatación del tronco arterial pulmonar. Ascitis leve.